HALLAZGOS: Árbol traqueo-bronquial principal permeable. Atelectasias subsegmentarias basales, bilaterales. No se observan imágenes de condensación ni nódulos mayores a 4mm. Superficies pleurales y pericardio sin alteraciones. Corazón de tamaño normal. Grandes vasos mediastínicos de trayecto y calibre normales. Pequeñas calcificaciones aórticas. Linfonodos paratraqueales superiores derechos aumentados de tamaño de hasta 22mm, con calcificaciones Cambios degenerativos en los cuerpos vertebrales dorso-lumbares con prominentes osteofitos anteriores y laterales.
IMPRESIÓN: Atelectasias subsegmentarias bibasales. Linfonodos mediastínicos aumentados de tamaño de aspecto inespecífico. Cambios degenerativos vertebrales dorsales. Ateromatosis aórtica y de vasos supraaórticos.